Descripción de hallazgos: Árbol traqueo-bronquial principal permeable. No se observa imágenes de condensación ni nódulos sospechosos. Moderado enfisema centrolobulillar en lóbulos superiores y paraseptal leve. Micronódulos centrolobulillares en vidrio esmerilado periféricos en los lóbulos superiores, compatibles con bronquiolitis respiratoria en relación con hábito tabáquico. Superficies pleurales y pericardio sin alteraciones. Corazón de tamaño normal. Calcificaciones de la válvula aórtica. Ateromatosis cálcica del origen de la arteria subclavia izquierda, coronarias y aorta abdominal. No se observa adenopatías. Algunos linfonodos hiliares derechos calcificados. Estudio torácico sin lesiones traumáticas ni destructivas. Hernias diafragmáticas posteriores con contenido adiposo.
Impresión: Enfisema pulmonar. Ateromatosis aorto-coronaria.